TOMOGRAFÍA COMPUTADA DE TÓRAX

HALLAZGOS:
Vía aérea principal permeable, con secreciones que ocupan parcialmente el bronquio lobar inferior izquierdo. Engrosamiento difuso de las paredes bronquiales. Extenso enfisema pulmonar paraseptal y centrolobulillar, con bulas apicales, la mayor de 8,1 cm a derecha. Persiste la masa cavitada periférica del lóbulo inferior derecho, mide 57 mm, ya que ha aumentado su extensión hacia medial en el segmento basal posterior (medía 54 mm). También ha aumentado levemente su componente líquido. Su pared tiene un grosor de 5 mm . Se observa tres nódulos con centro hipodenso adyacentes a la lesión principal, uno de 8 mm sin cambios (imagen 102 y los otros dos de 9 mm (imagen 93 y 108), que previamente medían 3 y 6 mm, respectivamente. Otros pequeños nódulos pulmonares bilaterales hasta 4 mm. No se observa derrame pleural. Corazón de tamaño normal. Calcificaciones parietales aórticas. Extensas adenopatías cervicales inferiores, mediastínicas e hiliares bilaterales, con centro hipodenso, dispuestas en conglomerados, que han aumentado de tamaño respecto a examen previo, a modo ejemplo, una de la región subcarinal que medía 26 mm mide 33 mm. A derecha determinan disminución de calibre de los bronquios, especialmente de los bronquios para el lóbulo inferior y compresión de la vena yugular interna derecha. Esqueleto torácico sin lesiones destructivas. Signos de daño hepático crónico asociado a hipertensión portal en los cortes visibles del abdomen. Extenso edema perivesicular.

IMPRESIÓN DIAGNÓSTICA:
Masa del lóbulo inferior derecho compatible con absceso pulmonar, de leve mayor tamaño, con nódulos satélite también de mayor tamaño. No es posible descartar lesión neoplásica subyacente. Aumento de tamaño de las adenopatías cervicales inferiores, mediastínicas e hiliares, con compresión secundaria de la vía aérea y de la vena yugular interna a derecha. Severo enfisema pulmonar. Pequeños nódulos pulmonares bilaterales de naturaleza indeterminada. Ateromatosis aórtica.